Descripción de hallazgos: Árbol tráqueo-bronquial principal permeable. Pequeña imagen nodular de 3 mm en la pared lateral izquierda de la tráquea superior, que pudiera corresponder a secreciones. No se observan imágenes de condensación. Enfisema pulmonar paraseptal y centrolobulillar bilateral, de predominio en lóbulos superiores. Nódulo pulmonar completamente calcificado de 5 mm en segmento anterior del lóbulo superior derecho, benigno. Tenues y escasas opacidades reticulares periféricas en los lóbulos inferiores, algunas en relación a focos de enfisema. No se observa bronquiolectasias ni panal. No se observa derrame pleural ni neumotórax. Grandes vasos mediastínicos de tamaño normal. Placas de ateroma de predominio hipodenso y superficie irregular en aorta y troncos supraaórticos. Corazón de tamaño normal. No se observa derrame pericárdico. Linfonodos mediastínicos de tamaño normal, algunos parcialmente calcificados. Pequeña fractura de aspecto antiguo del 3er arco costal anterior izquierdo. Imágenes hipodensas renales bilaterales de hasta 40 mm, de aspecto quístico.
Impresión: Enfisema pulmonar. Tenues opacidades reticulares periféricas en los lóbulos inferiores, que pudieran estar en contexto de enfisema o traducir mínima fibrosis. Ateromatosis aórtica y de troncos supraaórticos.